TC de tórax
Descripción de hallazgos: Árbol traqueo bronquial principal permeable. Pulmones sin imágenes de condensación. Nódulo de 4 mm en segmento anterior del lóbulo inferior izquierdo (imagen 163). Nódulo paracisural izquierdo de 4 mm, sugerente de linfonodo intrapulmonar. Superficies pleurales y pericardio sin alteraciones. Corazón de tamaño normal. Grandes vasos mediastínicos de trayecto y calibre normales. Leve ateromatosis cálcica de la aorta y troncos supraaórticos. No se observa adenopatías mediastínicas hiliares ni axilares. Esqueleto torácico sin lesiones traumáticas ni destructivas. Tubo Nódulos tiroideos bilaterales, uno calcificado de hasta 8 mm.
Impresión: Nódulo pulmonar izquierdo de naturaleza indeterminada. Ateromatosis aórtica y troncos supraaórticos. Nódulos tiroideos bilaterales.